Tomografía computada de tórax
Descripción de hallazgos: Examen técnicamente adecuado, con buena opacificación de la arteria pulmonar y sus ramas. No se observa defectos de llene en el árbol arterial pulmonar compatibles con trombos. Tronco de la arteria pulmonar de 25 mm de diámetro. Cámaras cardiacas de tamaño conservado, con relación VD/VI < 1. Pericardio sin alteraciones. Escasas placas ateromatosas calcificadas en el arco aórtico y la aorta descendente, en las arterias coronarias y en el origen de la subclavia, carótida común y vertebral izquierdas, esta última se origina del arco aórtico. Leve dilatación de arterias bronquiales hasta 3 mm. No se observa linfonodos mediastínicos aumentados de tamaño. Derrame pleural laminar bilateral. Árbol traqueo-bronquial principal permeable. Engrosamiento bronquial difuso. Menor extensión y tamaño de los focos de condensación parchados peribroncovasculares descritos en estudio previo, con predominio en lóbulos inferiores y lóbulo medio. Estos focos se asocian a bronquiectasias cilíndricas. Tenue vidrio esmerilado en el lóbulo superior derecho distribución central. Fracturas costales antiguas anteriores bilaterales sin cambios. Fractura por acuñamiento de los cuerpos vertebrales de D7, T12, L1 y L2. Bocio sin cambios.
Impresión diagnóstica: Examen sin evidencias de tromboembolismo pulmonar. Significativa disminución de los focos de condensación bilaterales. Resto sin variaciones significativas.